TOMOGRAFÍA COMPUTADA DE TÓRAX
HALLAZGOS: Árbol tráqueo-bronquial principal permeable. Imagen nodular irregular de 12 mm, con broncograma aéreo, en el segmento apical del LSD. Nodulo solido de 4 mm en el segmento apicoposterior del LSI. En ambos pulmones y particularmente en lingula, se observa areas con atenuación en vidrio esmerilado asociado a pequeñas densidades intralobulillares y septos engrosados. Nódulo calcificado en segmento lingular inferior. Enfisema centrolobulillar leve. Atelectasia subsegmentaria basal derecha. Leve derrame pleural izquierdo, con atelectasia de segmentos adyacentes. Aorta y troncos supraaórticos de calibre normal con calcificaciones parietales. Tronco de la arteria pulmonar de calibre aumentado, mide 31 mm. Ateromatosis de arterias coronarias.Calcificaciones en el plano valvular aórtico y mitral. Cavidades cardiacas de tamaño normal. No se observa linfonodos mediastínicos aumentados de tamaño. Lipoma intramuscular de 35 mm en región infraescapular izquierda.
IMPRESIÓN: Imagen nodular en LSD cuya naturaleza no es posible precisar. Se sugiere control en corto plazo y si persiste, considerarla lesión sospechosa de neoplasia. El vidrio esmerilado y los septos engrosados posiblemente son compatibles con edema cardiogénico. Leve derrame pleural izquierdo Tronco de la arteria pulmonar de calibre levemente aumentado lo que puede estar en el contexto de hipertensión pulmonar Ateromatosis aórtica, de troncos supraaórticos y arterias coronarias Calcificaciones en el plano valvular aórtico y mitral. Lipoma intramuscular en pared torácica posterior izquierda.